TC de tórax

Descripción de hallazgos:
Árbol traqueo-bronquial principal permeable. Pulmones parcialmente insuflados, con pequeñas bandas lineales atelectásicas de los segmentos posteriores que posiblemente estén en el contexto fenomenos hipoventilatorios por posición en decúbito dorsal. No se observan imágenes de condensación ni nódulos. Superficies pleurales y pericardio sin alteraciones. Corazón de tamaño normal. Grandes vasos mediastínicos de trayecto y calibre normales. No se observan linfonodos mediastínicos aumentados de tamaño. Esqueleto torácico sin lesiones traumáticas ni infiltrativas evidentes.

Impresión:
Examen sin hallazgos patológicos significativos.